Tomografía computada de tórax
Descripción de hallazgos: Árbol traqueobronquial principal permeable. Leve dilatación bronquial cilíndrica en el lóbulo inferior izquierdo. No se observa focos de condensación ni nódulos pulmonares de aspecto sospechoso. Trazas de enfisema centrolobulillar. Retracción pleural y atelectasia subsegmentaria basal derecha. No se observa derrame pleural. Grandes vasos mediastínicos de calibre normal. Ateromatosis aórtica. Corazón de tamaño normal. Pericardio sin alteraciones. No se observan linfonodos aumentado de tamaño. Cambios degenerativos de columna dorsal. No se observa lesiones óseas de aspecto agresivo. Pequeña hernia diafragmática posterior izquierda con contenido adiposo, sin signos de complicación.
Impresión diagnóstica: Ateromatosis aórtica.